Hallazgos: Cambios cicatriciales apicales sin variaciones. Persisten los signos de enfermedad pulmonar intersticial fibrosa con panalización en la regiones inferiores, leve reticulado y aumento de atenuación en vidrio esmerilado, sin cambios al comparar con estudio previo. Escasas imagenes de enfisema pulmonar. No se observan focos de condensación ni nódulos sospechosos. Corazón y grandes vasos sin variaciones. El tronco arterial pulmonar mide 26 mm. No se identifican lesiones óseas
Impresión: Secuela de TBC en el LSI. Enfermedad pulmonar intersticial fibrosa y leve enfisema, sin cambios al comparar con estudio anterior, posiblemente en relación a su patología de base.